TC de tórax
Hallazgos: Catéter de hemodiálisis con su extremo distal en orejuela derecha. Árbol tráqueo-bronquial principal permeable, con contenido con densidad de partes blandas en zona de declive, que luego de fase post tos desaparece, compatible con contenido mucoso. Grandes vasos mediastínicos de trayecto y calibre normal. El tronco de la arteria pulmonar mide 28 mm. La aorta ascendente mide 38 mm y la aorta descendente mide 23 mm. Pulmones bien insuflados, sin imágenes de condensación. Bandas atelectásicas subsegmentarias bibasales. No se observa derrame pleural ni neumotórax. Linfonodos mediastinitos normales. Corazón de tamaño normal. Sonda enteral avanzada hasta duodeno.
Impresión diagnóstica: Bandas atelectásicas subsegmentarias bibasales.